Informe de TC de tórax

Hallazgos:
Vía aérea principal permeable. Escasas secreciones traqueales. Se mantiene el leve engrosamiento de las paredes bronquiales. No han aparecido focos de condensación ni opacidades en vidrio esmerilado. Atelectasias del LII con reexpansión parcial del segmento superior. Atelectasia parcial del LID, sin cambios. Catéter de drenaje pleural izquierdo. Se mantiene el derrame pleural izquierdo con densidad de agua, observándose un pequeño lóculo de ubicación apical y posterior. Derrame pleural derecho laminar. No se observa engrosamiento ni realce de las hojas pleurales. Drenaje de tipo pigtail, sin cambios de posición, situado en el espacio pleural posterior izquierdo. Grandes vasos mediastínicos de calibre conservado. Catéter venoso de inserción periférica derecho, con extremo distal en vena cava superior. Corazón de tamaño normal. No se observa derrame pericárdico. Aumento de tamaño de linfonodos hiliares izquierdos hasta 11 mm en su diámetro menor. No han aparecido lesiones de aspecto agresivo en el esqueleto torácico. Sonda enteral con extremo distal infradiafragmático.

Impresión:
Leve derrame pleural izquierdo. Derrame pleural derecho laminar. Atelectasias parciales de ambos lóbulos inferiores. Resto del estudio sin cambios significativos.